TC de tórax

Descripción de hallazgos:
Examen técnicamente adecuado, con buena opacificación de la arteria pulmonar y sus ramas. Defectos de llene centrales compatibles con trombos agudos en la arteria para el lóbulo inferior izquierdo y arteria común para los segmentos basales izquierdos y segmentaria para segmento basal posterior ipsilateral. Tronco de la arteria pulmonar de 23 mm de diámetro. Cámaras cardiacas de tamaño conservado, con relación VD/VI < 1. Restantes grandes vasos mediastínicos sin alteraciones. Aorta ascendente mide 36 mm. de diámetro mayor. No se observan linfonodos mediastínicos aumentados de tamaño. Superficies pleurales y pericardio sin alteraciones. No se observa derrame Árbol traqueo-bronquial principal permeable. Pulmones adecuadamente insuflados, sin imágenes de condensación ni nódulos sospechosos. Escaso enfisema centrolobulillar y paraseptal. Atelectasias subsegmentarias bibasales. Esqueleto torácico sin lesiones traumáticas ni infiltrativas evidentes. Incidentalmente se observa trombosis de la vena cava inferior y del territorio venoso iliaco, descritas en tomografía computada de abdomen reciente.

Impresión:
Tromboembolismo pulmonar agudo segmentario izquierdo, sin sobrecarga de cámaras derechas. Enfisema pulmonar. Atelectasias subsegmentarias bibasales. *Nota: Se avisa a enfermero de piso EU. [NOMBRE] a las 20:28 hrs. de hoy.